Hallazgos: Estudio parcialmente por hipoinsuflación y movimiento. Cambios postquirúrgicos de revascularización miocárdica, con esternotomía con suturas metálicas continuas y adecuado afrontamiento de las superficies óseas. Aumento de densidad del plano dermo - epidérmicos de la región pre-esternal y presencia de escasas burbujas en la región supraesternal. En el mediastino anterior se aprecia leve cantidad de burbujas y de líquido libre, con escaso contenido hiperdenso en región paracardíaca izquierda, posiblemente hemático. Aorta ascendente de calibre normal, con aumento de densidad del los tejidos periaórticos en aorta ascendente, a considerar en contexto postquirúrgico reciente. Placas ateromatosas cálcicas en aorta y en vasos coronarios nativos. Ateromatosis cálcica de los troncos supraaórticos Puente aorta circunfleja y Lima DA. Vía aérea principal permeable. Persisten las imágenes de vidrio esmerilado parcheado bilateral, de predominio en lóbulos inferiores. Han aumentado las atelectasias subsegmentarias de los segmentos posteriores de ambos lóbulos superiores e inferiores. Leve derrame pleural bilateral de densidad líquida y algo mayor a izquierda, aunque menor con respecto estudio previo. Restantes grandes vasos mediastínicos de calibre normal. No se observan linfonodos mediastínicos aumentados de tamaño. Corazón de tamaño normal. Clips quirúrgicos de revascularización miocárdica en mediastino y cables epicárdicos.
Impresión: Cambios postquirúrgicos de revascularización miocárdica, con leve cantidad de líquido libre y escaso de aspecto hemático en mediastino anterior. Considerar en contexto postquirúrgico reciente. Persisten las opacidades en vidrio esmerilado bilateral, que pueden corresponder a edema pulmonar o ser de origen inflamatorio infeccioso. Derrame pleural bilateral leve, de menor cuantía con respecto a estudio previo. Resto del estudio sin cambios.